TC de tórax

Descripción de hallazgos:
Adecuado contraste de la arteria pulmonar y sus ramas, no se observaron defectos de llenado compatibles con trombos. Tronco de la arteria pulmonar mide 19 mm. Corazón de tamaño normal. Pericardio fino. Aorta torácica de calibre normal. Arteria carótida común izquierda y tronco braquiocefálico emergen en conjunto desde arco aórtico como variante anatómica. No se observa derrame pleural ni adenopatías. Vía aérea principal permeable. Nódulo solido subpleural de 3 mm en unión de segmentos apical y posterior del LSD (imagen 120). Pequeños nódulos calcificados de hasta 3 mm en segmento anterior del LSD (imagen 176 y 133) y en segmento basal posterior del LID (195), compatible con granulomas. No se observan focos de condensación. Esqueleto torácico sin lesiones de aspecto agresivo ni infiltrativo.

Impresión:
Examen sin hallazgos significativos.